Informe de TC de tórax

Descripción de hallazgos:
Árbol traqueo-bronquial principal permeable. Pulmones poco insuflados, con patrón reticular periférico de discreto predominio basal, con algunas bronquielectasias bibasales. Areas en vidrio esmerilado asociada a engrosamiento septal interlobulillar bilateral en ambos campos pulmonares, de predominio en lóbulos superiores. No se observan nódulos mayores a 6 mm. Superficies pleurales y pericardio sin alteraciones. Corazón de tamaño normal. Arteria subclavia derecha aberrante. Aorta con calcificaciones parietales. Resto de grandes vasos mediastínicos de trayecto y calibre normales. No se observan linfonodos mediastínicos aumentados de tamaño. Fractura de aspecto antiguo del cuerpo vertebral de T4.

Impresión diagnóstica:
Enfermedad intersticial difusa patrón no UIP, que podría estar en contexto de reagudización o cuadro infeccioso asociado. Correlacionar con cuadro clínico. Como variante anatómica se observa arteria subclavia aberrante. Aplastamiento antigua de cuerpo vertebral de T4.